Informe de TC de tórax

Descripción de hallazgos:
Se obtuvo adecuada opacificación del tronco de la arteria pulmonar, el que mide 2.1 cm y se encuentra permeable al igual que sus ramas intrapulmonares. El corazón está levemente aumentado de tamaño, en forma global, pero no hay dilatación del ventrículo derecho, tampoco hay trombos intracavitarios. La tráquea y los bronquios principales se encuentran permeables. Hay oclusión por contenido hipodenso del bronquio lobar inferior derecho con broncograma mucoso y condensación post obstructiva distal. Mínimo enfisema paraseptal en lóbulos superiores. Atelectasia pasiva de la base izquierda. Derrame pleural bilateral levemente mayor a derecha, sin realce significativo de las hojas pleurales. No observo adenopatías mediastínicas, hiliares, ni supraclaviculares. Fracturas costales bilaterales. Acuñamiento y esclerosis de los cuerpos vertebrales D12, D10, D7 y D6, con presencia de gas intradiscal. Aorta torácica de calibre normal, con moderada ateromatosis.

Impresión diagnóstica:
Sin evidencias de trombo embolismo actual. Oclusión por aparente tapón mucoso del bronquio lobar inferior derecho, condensación distal post obstructiva. Atelectasia bibasal. Derrame pleural bilateral mayor a derecha. Fracturas costales bilaterales, fracturas vertebrales flexo compresivas múltiples dorsales.